Tomografía computada de tórax

Descripción de hallazgos:
Árbol tráqueo-bronquial principal permeable. Engrosamiento bronquial bilateral. Grandes vasos mediastínicos de trayecto normal. Placas de ateroma calcificado en cayado aórtico. La aorta ascendente mide 41 mm. El tronco de la arteria pulmonar mide 29 mm. Pulmones bien insuflados, con atelectasias pasivas bibasales asociadas con leve derrame pleural bilateral. Opacidades en banda de morfología irregular en lóbulo superior derecho y lóbulo medio. No se observa linfonodos mediastínicos aumentados de tamaño. Ganglio paratraqueal superior derecho calcificado. Corazón de tamaño normal. Leve derrame pericárdico. Catéter venoso central con su lumen distal en vena cava superior. Espondilosis dorsal.

Impresión diagnóstica:
Leve derrame pleural bilateral y atelectasias basales posteriores Leve derrame pericárdico. Ateromatosis cálcica de cayado aórtico y leve dilatación de aorta ascendente.